Tomografía computada de tórax

Hallazgos:
Traquea y bronquios principales permeables. Parénquima pulmonar sin alteraciones. Pequeño nódulo de 4 mm en la periferia del segmento anterior del lóbulo superior izquierdo. No se observan condensaciones. Corazón de tamaño normal. Pericardio y superficies pleurales sin alteraciones. Vasos mediastinos de de calibre y trayecto conservado. En particular no se observan alteraciones a nivel del hilio izquierdo. La prominencia descrita en radiografía previa corresponde a la arteria pulmonar con disposición horizontal. La aorta ascendente mide 26 mm y la descendente de 21 mm. El tronco de la arteria pulmonar mide 24 mm. No se observan linfonodos mediastínicos aumentados de tamaño. Esqueleto torácico sin alteraciones.

Impresión diagnóstica:
Pequeño nódulo de naturaleza indeterminada.